TC DE TÓRAX

HALLAZGOS:
Árbol traqueo-bronquial principal permeable. No se observa focos de condensación ni nódulos sospechosos. Superficies pleurales y del pericardio sin alteraciones. Corazón de tamaño normal. Grandes vasos mediastínicos de calibre conservado. Placas de ateroma calcificadas aórticas y en el origen de la arteria subclavia izquierda. No se observan linfonodos mediastínicos mayores de 10 mm. Esqueleto torácico sin lesiones óseas destructivas evidentes. Cambios degenerativos dorsales.

IMPRESIÓN DIAGNÓSTICA:
Estudio sin evidencia de diseminación torácica de primario conocido. Ateromatosis aórtica.